TOMOGRAFÍA COMPUTADA DE TÓRAX
DESCRIPCIÓN DE HALLAZGOS: Se logra adecuado contraste a nivel de arteria pulmonar y ramas segmentarias. No se observan defectos de llene sugerentes de trombos. Tronco de la arteria pulmonar dilatado con un diámetro máximo de 4,4cm y arterias interlobares también dilatadas. Cámaras cardiacas de tamaño aumentado normal, principalmente el ventrículo izquierdo, sin desviación de septo y con relación VD/VI menor a 1. Árbol tráqueo-bronquial principal permeable. Pulmones bien insuflados, sin imágenes de condensación. Áreas con mosaico de perfusión bilateral. Áreas de reacción fibrótica periosteofitos de columna dorsal. No se observa derrame pleural. No se observan linfonodos mediastínicos aumentados de tamaño.
IMPRESIÓN: Examen negativo para tromboembolismo pulmonar. Signos de hipertensión pulmonar. Cardiomegalia.